TC de tórax
Antecedentes clínicos: Cáncer de colon operado hace cuatro años. Se cuenta con examen de 2015.
Hallazgos: Vía aérea principal permeable. No se observa focos de condensación. Mínimo enfisema pulmonar en lóbulos superiores, con bula subpleural en el lóbulo superior izquierdo en el segmento anterior de 39 mm, sin cambios significativos. Pequeño nódulo de 2 mm en el segmento basal anteromedial del lóbulo inferior izquierdo (imagen 107), sin cambios. No se observa nódulos pulmonares sospechosos ni derrame pleural. Persiste imagen hipodensa excéntrica en vena yugular interna izquierda y tronco venoso braquiocefálico izquierdo descrita en examen previo, sugerente de trombo. Dilatación del arco aórtico hasta 43 mm. Calcificaciones parietales aórticas. Corazón de tamaño conservado. Calcificaciones coronarias. No se observa derrame pericárdico. Linfonodos mediastínicos de tamaño normal. Esqueleto torácico sin lesiones destructivas. Acentuados cambios degenerativos en columna dorsal y lumbar.
Impresión: Pequeño nódulo pulmonar de lóbulo inferior izquierdo estable en tamaño. Ateromatosis aortocoronaria y dilatación del arco aórtico. Enfisema pulmonar y bula del lóbulo superior izquierdo, sin cambios. Trombo de aspecto crónico venoso yugular y braquiocefálico izquierdo